Informe de TC de tórax

Hallazgos:
Tubo endotraqueal con extremo distal a 22 mm de la carina. Tráquea y bronquios principales permeables, con algunas secreciones en relación al tubo endotraqueal. Focos de condensación en língula y ambos segmentos anteriores de los lóbulos superiores. Engrosamiento septal liso difuso. Derrame pleural bilateral mayor a izquierda, de mayor cuantía que en estudio previo. Determina atelectasia pasiva parcial de ambos lóbulos inferiores. Corazón de tamaño normal. Calcificaciones coronarias. No se observa derrame pericárdico. Aumento de calibre del tronco de la arteria pulmonar, mide 33 mm. Catéter venoso central derecho, sin cambios. Sonda enteral. Resto sin variaciones significativas.

Impresión:
Focos de condensación en ambos lobulos superiores, de aspecto inflamatorio-infeccioso. Signos de edema pulmonar asociados a derrame pleural bilateral, de mayor cuantía. Atelectasia parcial de ambos lóbulos inferiores. Dilatación del tronco de la arteria pulmonar, que sugiere hipertensión pulmonar.